Informe de TC de tórax

Hallazgos:
Árbol traqueo-bronquial principal permeable. No observo imágenes de condensación. No hay variaciones en el número ni en el tamaño de los nódulos pulmonares bilaterales. El mayor de ellos mide 6 mm de localización pericisural en el lóbulo medio. Tampoco hay cambios en el quiste pulmonar del LSD. Superficies pleural y pericárdica sin alteraciones. Corazón de tamaño normal. Calcificaciones en la válvula aórtica. Grandes vasos mediastínicos de trayecto y calibre normales. No se observa linfonodos mediastínicos aumentados de tamaño. Esqueleto torácico sin lesiones traumáticas ni infiltrativas evidentes.

Impresión:
Nódulos pulmonares bilaterales, sin variaciones respecto a control previo.